Informe de TC de tórax
Descripción de hallazgos: Cambios postquirúrgicos de lobectomía inferior derecha. Tráquea y árbol bronquial principal permeable. No se observa focos de condensación. El nódulo en vidrio esmerilado en el segmento anterior del lóbulo superior izquierdo (imagen 92) se mantiene sin cambios significativos desde el 2015. No han aparecido otros nódulos. No se observa neumotórax. Líquido pleural laminar residual a derecha. Corazón de tamaño normal. Calcificaciones en el plano valvular aórtico. Pericardio sin alteraciones. Grandes vasos mediastínicos de calibre y trayecto conservados. Ateromatosis calcificada del arco aórtico y aorta descendente. No se observa linfonodos mediastínicos aumentados de tamaño. Espondilosis dorsal. No se observa lesiones óseas agresivas. Escaso tejido tímico en mediastino prevascular, posiblemente hiperplasia.
Impresión diagnóstica: Control de cáncer pulmonar operado, sin signos de recidiva. Nódulos en vidrio esmerilado pulmonar izquierdo, estables con respecto a estudio previo. Ateromatosis aórtica.